TC de tórax

Descripción de hallazgos:
Adecuada opacificación de la arteria pulmonar y sus ramas, sin observarse defectos de llene sugerentes de trombos. Tronco de la arteria pulmonar mide 3,2 cm. Relación VD/VI menor a 1. Corazón aumentado de tamaño. Hipertrofia ventricular izquierda. No reobserva derrame pericardico. Traquea y bronquios principales permeables. Se observa múltiples focos de condensación distribuidos de forma difusa por todo el parénquima pulmonar, de predominio de lóbulos inferiores. No se observa derrame pleural. No se observa linfonodos mediastínicos ni hiliares aumentados de tamaño.

Impresión:
Examen negativo para tromboembolismo pulmonar. Focos de condensación múltiples en ambos campos pulmonares.